Tomografía computada de tórax

Hallazgos:
Árbol traqueo-bronquial principal permeable con abundantes secreciones en bronco fuente y lobar inferior izquierdos y en el bronquio para el segmento superior del LID. Opacidad triangular de base pleural de aspecto de contornos irregulares en el segmento anterior del LSI. Nódulos pulmonares sólidos, de 7 mm en en segmento lateral del LM mm (imagen 195, serie 4), de 5 mm en segmento anterior del LSI (imagen 119) y otro de mayor tamaño mide 8 mm en el segmento basal lateral del LII (imagen 224). Opacidades aisladas en vidrio esmerilado en el segmento anterior del lóbulo superior derecho, inespecíficas. Enfisema centrolobulillar y paraseptal de predominio en ambos lóbulos superiores. Múltiples focos de engrosamiento nodular de la pleura parietal a izquierda, los de mayor tamaño miden hasta 30 mm ubicados en la pleura parietal posterior adyacente al segmento superior del LII. Derrame pleural izquierdo con densidad líquida, de leve cuantía. Múltiples adenopatías subcarinales e hiliares pulmonares bilaterales, las de mayor tamaño en el hilio izquierdo miden hasta 20 mm, donde comprimen parcialmente la vena pulmonar superior izquierda. Corazón aumentado de tamaño, a expensas principalmente de las aurículas. Aorta elongada con calcificaciones parietales y algunas placas hipodensas irregulares en la aorta descendente. Resto de los grandes vasos mediastínicos de trayecto y calibre normales. Ateromatosis de vasos supraórticos y del origen de la arteria vertebral derecha, con estenosis de al menos un 50% a este último nivel. Esqueleto torácico sin lesiones traumáticas ni infiltrativas evidentes. Cambios degenerativos vertebrales multisegmentarios. Nódulo suprarrenal derecho de 14 mm. Divertículos de colon.

Impresión diagnóstica:
Engrosamiento nodular de la superficie pleural izquierda compatible con enfermedad neoplásica. Derrame pleural izquiedo de leve cuantía. Foco de condensación periférico superior izquierdo inespecífico. Enfisema pulmonar leve. Cardiomegalia. Ateromatosis aórtica y de vasos supraorticos. Estenosis de aspecto ateromatoso de la arteria vertebral derecha. Nódulo suprarrenal derecho, indeterminado.